Tomografía computada de tórax

Descripción de hallazgos:
Tráquea y bronquios principales de calibre normal, permeables. Engrosamiento intersticial periférico y axial liso, con vidrio esmerilado peribroncovascular bilateral. No se identifica áreas de condensación ni nódulos de morfología sospechosa. Algunas calcificaciones dendritiformes en segmentos basal posterior y lateral del lóbulo inferior derecho y mínimo retículo subpleural bibasal. Derrame pleural bilateral laminar. El VI se encuentra dilatado con 54 mm de diámetro, presenta adelgazamiento parietal apical, con imagen lineal hipodensa subendocardíca de aspecto secuelar isquémico. Aumento de tamaño auricular izquierdo. Se identifica defecto hipodenso en orejuela izquierda con caracteres de trombo. Cambios de cirugía de revascularización miocárdica. Arteria pulmonar de calibre normal. Aorta de calibre normal, con placas de ateroma calcificadas en las paredes. Calcificación en origen de arteria subclavia izquierda. Marcapasos pectoral izquierdo con electrodo con extremo distal en ápice del VD. Cerclajes esternales continuos. Adenopatía paratraqueal inferior derecha que mide 13 mm. No se identifica lesiones óseas destructivas. Importantes cambios degenerativos de la columna cérvico dorsal asociado a DISH. En arcos laterales de la cuarta y quinta costilla derechas se observa lesiones líticas insuflantes a de aspecto no agresivo. Secuelas de fracturas costales posteriores. No se identifica otras lesiones óseas.

Impresión:
Signos de edema pulmonar. Cardiomegalia a expensas de cavidades izquierdas, con infarto apical en VI y trombo en orejuela izquierda. Ateromatosis aortocoronaria y en origen subclavia izquierda Pequeña adenopatía mediastínica derecha. Lesiones óseas costales derechas indeterminadas, de aspecto no agresivo.